Tomografía computada de tórax

Hallazgos:
Vía aérea permeable. Parénquima sin focos de condensación o nódulos mayores de 5 mm. Pleura normal. Aorta de trayecto y calibre conservado. Troncos supraaórticos permeables. No se observan hallazgos sospechosos de vasculitis. Arteria pulmonar de calibre normal. No se observan defectos de llene en el territorio vascular pulmonar que sugieran trombos. Corazón normal. Linfonodos hiliares y mediastínicos de tamaño normal. Estructura ósea sin lesiones.

Impresión:
Examen sin hallazgos significativos.